INFORME DE TC DE TÓRAX

HALLAZGOS:
Árbol traqueobronquial principal permeable. Pulmones adecuadamente insuflados, sin imágenes de condensación, Al menos 8 nódulos calcificados bilaterales, siendo el mayor de 9 mm, en segmento posterior de lóbulo superior derecho. Bandas atelectásicas bibasales. Superficies pleurales y pericardio sin alteraciones. Corazón de tamaño normal. Grandes vasos mediastínicos de trayecto y calibre normales. No se observan linfonodos mediastínicos aumentados de tamaño. Esqueleto torácico sin lesiones traumáticas ni infiltrativas evidentes Linfonodo axilar izquierdo calcificado.

IMPRESIÓN:
Nódulos pulmonares calcificados de aspecto benigno.